TC de tórax

Hallazgos:
Árbol traqueo-bronquial principal permeable. Disminución de volumen de aspecto cicatricial del lóbulo superior derecho, principalmente de su segmento apical, del segmento medial del lóbulo medio y del segmento superior del lóbulo inferior izquierdo, asociado a bronquiectasias y a cavidad quística de 14 mm perihiliar izquierda. No se observan nódulos mayores a 3 mm ni focos de condensación. Superficies pleurales y pericardio sin alteraciones. Corazón de tamaño normal. Calcificaciones coronarias. Grandes vasos mediastínicos de trayecto y calibre normales. Ateromatosis cálcica aórtica y de vasos supra aórticos. No se observan linfonodos mediastínicos aumentados de tamaño. Tiroides de parénquima heterogéneo, con nódulo calcificado de 12 mm en el lóbulo tiroideo derecho. Esqueleto torácico sin lesiones.

Impresión:
Disminución de volumen asociado a bronquiectasias de aspecto cicatricial en lóbulo superior derecho, lóbulo medio y lóbulo inferior izquierdo. Cavidad quística perihiliar izquierda. Ateromatosis cálcica aorto-coronaria y de vasos supra aórticos. Nódulo tiroideo derecho calcificado. Se sugiere estudio dirigido.